INFORME DE TC DE TÓRAX

ANTECEDENTES CLÍNICOS:
Aneurisma de aorta abdominal infrarrenal.

HALLAZGOS:
Válvula aórtica protésica, de características tomográficas normales. Aorta ascendente de trayecto y calibre conservado, mide 31 mm. El cayado aórtico mide 24 mm y la aorta descendente 25 mm. Placas de ateroma en la pared aórtica del cayado y aorta descendente, sin signos de complicación. Troncos supraaórticos permeables. Placas de ateroma en el trayecto de la arteria subclavia izquierda proximal, que no determina estenosis significativa. El nacimiento de las arterias coronarias es normal. Placas de ateroma en arterias coronarias. Arteria pulmonar de calibre conservado. Corazón de tamaño normal. Válvula mitral protésica. No se observan adenopatías hiliares o mediastínicas. Tráquea y bronquios permeables. No se observan focos de condensación ni nódulos sospechosos. Superficies pleurales normales, sin derrame. Suturas metálicas esternales.

IMPRESIÓN:
Prótesis valvular mitral y aórtica. Aterosclerosis aórtica y coronaria.